Informe de TC de tórax
Hallazgos: Tráquea permeable. Pequeños traqueoceles de hasta 8 mm. Bronquio izquierdo estenótico en relación a una adenopatía hiliar de alrededor de 15 mm. Disminución de volumen pulmonar izquierda. Bronquiectasias varicosas y cilíndricas en todos los segmentos izquierdos, mayores en los basales. Enfisema del lóbulo medio. Opacidades peribroncovasculares y subpleurales subsegmentarias izquierdas. Grandes vasos mediastínicos de trayecto y calibre normal. Engrosamiento adiposo subpleural izquierdo. No se observa derrame pleural. Corazón de tamaño normal. Aorta tortuosa, con placas ateromatosas. No se observa linfonodos mediastínicos aumentados de tamaño. Quiste simple hepático de 10 mm.
Impresión: Estenosis bronquial por adenopatía hiliar y bronquiectasias izquierdas, asociadas a áreas de fibrosis y disminución de volumen pulmonar, de aspecto secuelar. Enfisema pulmonar.